Hallazgos:
Se obtuvo adecuada representación del tronco y las ramas de la arteria pulmonar mediante la inyección de contraste endovenoso. El tronco de la arteria pulmonar es de calibre normal al igual que las ramas intra-pulmonares. No se demostró defectos que sugieran presentan de trombos. Discreta hipertrofia de las arterias bronquiales que como variante nacen de la arteria subclavia izquierda. Pulmones poco insuflados, con bandas atelectásicas en ambas bases, sin áreas de consolidación ni evidencia de infarto pulmonar.

Impresión:
Sin evidencias de tromboembolismo pulmonar actual.